DESCRIPCIÓN DE HALLAZGOS: Artefacto de movimiento, que degrada la calidad de la imagen. Vía aérea principal permeable. Extensas opacidades en vidrio esmerilado pulmonares bilaterales de distribución en parche, asociadas a engrosamiento intralobullillar especialmente en los lóbulos inferiores. Pequeños focos de condensación en la periferia del lóbulo medio y en segmentos basales de los lóbulos inferiores. No se observa derrame pleural ni neumotórax. Grandes vasos mediastínicos de trayecto y calibre conservados. Corazón de tamaño conservado. Catéter venoso yugular derecho con extremo en vena cava superior. Linfonodos mediastínicos e hiliares de tamaño normal. Nódulo sólido de 8 mm en el plano subcutáneo de la región pectoral izquierda.
IMPRESIÓN: Opacidades en vidrio esmerilado y escasas de relleno alveolar bilaterales, de aspecto inflamatorio- infeccioso. Entre las etiologías posibles considerar neumonia viral u oportunista. Nódulo sólido subcutáneo pectoral izquierdo de naturaleza indeterminada.